TOMOGRAFÍA COMPUTADA DE TÓRAX
DESCRIPCIÓN DE HALLAZGOS: Árbol traqueo-bronquial principal permeable. Pulmones adecuadamente insuflados. Opacidades en vidrio esmerilado bilaterales y difusas sin una clara distribución predominante, asociada a engrosamiento septal de predominio posterior y basal derecho. También se aprecian áreas con tendencia a la consolidación en los segmentos posteriores de ambos lóbulos superiores y en el segmento superior del lóbulo inferior derecho, asociado a pequeño quiste de 6 mm que puede corresponder a un pequeño pneumatocele. Leve derrame pleural derecho. Pericardio sin alteraciones. Leve neumomediastino. Corazón de tamaño normal. Grandes vasos mediastínicos de trayecto y calibre normales. No se observan linfonodos mediastínicos aumentados de tamaño. Esqueleto torácico sin lesiones. Incidentalmente e aprecian cálculos renales bilaterales, de hasta 37 mm de diámetro mayor, asociado a leve hidronefrosis bilateral. HALLAZGOS: Los hallazgos descritos a nivel pulmonar
IMPRESIÓN DIAGNÓSTICA: Leve neumomediastino. Leve derrame pleural derecho. Nefrolitiasis bilateral asociado a hidronefrosis.